TC de tórax
Hallazgos: Tráquea y bronquios fuentes permeables. Opacidades nodulares centrolobulillares mal definidos, algunos con distribución en árbol en brote, asociadas a tenues áreas en vidrio esmerilado y fenómenos de impactación mucosa de la vía aérea distal en el segmento medial del lóbulo medio. No se observa focos de condensación ni nódulos pulmonares sospechosos. Superficies pleurales lisas. Corazón de tamaño normal. Pericardio sin alteraciones. Grandes vasos mediastínicos de calibre conservado. El tronco de la arteria pulmonar mide 24 mm. No se identifican linfonodos mediastínicos aumentados de tamaño. Tiroides algo heterogénea. No se aprecian lesiones óseas destructivas. Pequeñas hernias diafragmáticas posteriores con contenido adiposo.
Impresión diagnóstica: Hallazgos compatibles con bronquiolitis infecciosa del lóbulo medio.